TC de tórax

Hallazgos:
Árbol traqueo-bronquial principal permeable. Se ha instalado un tubo endotraqueal posicionado a 34 mm de la carina. Escasas secreciones traqueales y en bronquio fuente derecho. Retículo periférico de predominio basal, reflejando fenómenos fibróticos corticales, sin cambios. No se han agregado focos de condensación ni nódulos sospechosos. Nódulo subpleural parcialmente calcificado de 8 mm en la língula. Enfisema centroacinar no confluente y mínimo paraseptal de predominio en lóbulos superiores. Derrame pleural bilateral leve, de discreto mayor cuantía y de predominio a izquierda. Corazón de tamaño normal. Calcificaciones en vasos coronarios. Disminución del derrame pericárdico, actualmente de leve cuantía. Ateromatosis severa de la aorta torácica, con placas ulceradas de aspecto vulnerables en el arco y segmento descendente y ulcera ateromatosa de la aorta ascendente, sin cambios. Estenosis moderada del origen de arteria subclavia izquierda, sin cambios. No se observan linfonodos mediastínicos aumentados de tamaño. No se identifican lesiones óseas de aspecto agresivo. Cambios degenerativos en columna multisegmentarios. Sonda enteral cursando por esófago torácico con extremo dirigido avanzado a abdomen.

Impresión diagnóstica:
Derrame pleural bilateral leve, de discreta mayor cuantía. Disminución del derrame pericárdico, actualmente leve. Ateromatosis aortocoronaria con placas ulceradas de aspecto vulnerable, sin cambios. Leve enfisema pulmonar y cambios fibróticos corticales en contexto de enfermedad relacionada al hábito tabáquico.